Descripción de hallazgos: Examen técnicamente adecuado, con buena opacificación de la arteria pulmonar y sus ramas. El tronco de la arteria pulmonar mide 27 mm. No se identifican defectos de llene en arterias pulmonares compatibles con trombo. Árbol tráqueo-bronquial principal permeable. Elevación del hemidiafragma derecho, atelectasia basal asociada. Aorta toracica de calibre normal, emergencia habitual de troncos supraaórticos. Vena cava superior permeable. No se identifican condensación ni nódulos. No se observa derrame pleural ni neumotorax. No se observa linfonodos mediastínicos aumentados de tamaño. Corazón de tamaño normal. Gran masa cervical derecha.
Impresión diagnóstica: Examen sin evidencia de tromboembolismo pulmonar actual.